TC DE TÓRAX

DESCRIPCIÓN DE HALLAZGOS:
Se obtiene contraste adecuado de la arteria pulmonar y sus ramas. No se observa defecto de llene sugerente de trombo. El tronco de la arteria pulmonar se observa de calibre normal. No se observa neumotórax ni derrame pleural. Arbol traqueobronquial permeable Tenues densidades subpleurales en ambas bases, posiblemente por fenómenos de hipoventilación. En el segmento basal posterior del lóbulo inferior derecho, se observa además una opacidad focal periférica que pudiera corresponder a un foco inflamatorio infeccioso.